TC DE TÓRAX
DESCRIPCIÓN DE HALLAZGOS: Moderado engrosamiento bronquial bilateral, mayor a derecha. Masa pulmonar izquierda en el lóbulo superior de aspecto neoplásico que mide 7,1 x 6 cm, con signos de obstrucción del bronquio para la língula. Esta lesión contacta ampliamente con la cisura mayor, presenta contornos lobulados y su estructura es levemente heterogénea con uso de contraste. Contacta también con las estructuras hiliares izquierdas y con el tejido adiposo del mediastino, con signos de invasión local a este nivel. En el resto del parénquima se observan numerosos nódulos distribuidos de forma al azar, de distintos tamaños, variando desde 2 mm hasta los 23 mm, algunos con bordes espiculados y otros con bordes bien definidos, heterogéneos con uso de contraste. Adenopatías paratraqueal, subcarinal e hiliares de hasta 18 mm. Las adenopatías del lado izquierdo se confunden con la lesión descrita. Derrame pleural bilateral, leve derecha y moderado izquierda, sin evidentes engrosamientos nodulares. Extenso enfisema centrolobulillar y paraseptal, de predominio en los lóbulos superiores, con algunas bulas en los ápices. Aorta torácica de trayecto y calibre conservado. Placas de ateroma en la pared aórtica y troncos supraaórticos. Moderada estenosis de arteria subclavia izquierda. Calcificaciones en arterias coronarias. Corazón de tamaño normal. Leve a moderado derrame pericárdico. incidentalmente se observa un engrosamiento de la pared del esófago en el tercio medio, de hasta 10 mm. Fractura consolidada de clavícula derecha. Resto de esqueleto torácico sin lesiones traumáticas ni infiltrativas. Espondilosis dorsal. Linfonodos cervicales inferiores izquierdo levemente aumentados de tamaño. Múltiples lesiones hipovascualres hepáticas de aspecto quístico. Engrosamiento de la glándula suprarrenal izquierda. Adenopatías retroperitoneales de hasta 11 mm en el eje menor.
IMPRESIÓN DIAGNÓSTICA: Masa pulmonar izquierda de aspecto neoplásico. Múltiples nódulos pulmonares bilaterales compatibles con implantes secundarios. Adenopatías hiliares y mediastínicas. Derrame pleural, leve a derecha y moderado a izquierda. Derrame pericárdico leve a moderado. Enfisema pulmonar. Engrosamiento de la pared del esófago. Adenopatías retroperitoneales.